Hallazgos:
Árbol traqueo-bronquial principal permeable. No se observan imágenes de sin imágenes de condensación ni nódulos. Bandas atelectásicas basales bilaterales y lingulares. Leve engrosamiento de las paredes bronquiales Superficies pleurales y pericardio sin alteraciones. Corazón de tamaño normal. Grandes vasos mediastínicos de trayecto y calibre normales. Tronco de la arteria pulmonar de 30 mm, sin cambios. Algunas placas ateroma parcialmente calcificado del arco aórtico. No se observan linfonodos mediastínicos aumentados de tamaño. Múltiples lesiones óseas líticas del esqueleto torácico y fracturas por aplastamiento en cuerpos vertebrales dorsales descritas en exámenes previos, sin cambios significativos. Fracturas en arcos costales anteriores segundo y cuarto izquierdos con signos de consolidación, sin cambios.

Impresión:
Bandas atelectásicas bilaterales, sin cambios. Ateromatosis aórtica. Resto del estudio sin variaciones.